HALLAZGOS: Traquea y bronquios principales permeables, de calibre conservado. Tenues densidades centrolobulillares en vidrio esmerilado en el lóbulo superior derecho. Nódulo sólido de 4 mm en el segmento anterior del LSD, sin cambios. No se observa nuevos nódulos. Grandes vasos mediastínicos de calibre normal. La arteria pulmonar mide 22 mm, la aorta ascendente 30 mm y descendente 21 mm. No se observan linfonodos mediastínicos, hiliares ni parietales aumentados de tamaño. Corazón de tamaño normal. Pleura y pericardio sin alteraciones. Esófago dilatado, sin cambios. Estructura ósea sin alteraciones significativas.
IMPRESIÓN: Las imágenes centrolobulillares descritas en el lóbulo superior pueden corresponder a proceso infeccioso en evolucion. Nódulo pulmonar sin cambios.